Tomografía computada de tórax
Hallazgos: Árbol tráqueo bronquial principal permeable. No se observan imágenes de condensación ni nódulos pulmonares mayores de 4 mm. Pequeño nódulo aparentemente calcificado de 2 mm en el segmento superior del lóbulo inferior izquierdo (imagen 53). Superficies pleurales y pericardio sin alteraciones. Corazón de tamaño normal. Grandes vasos mediastínicos de calibre y trayecto normales. Placa de ateroma parcialmente calcificada en el arco aórtico. No se observa linfonodos mediastínicos aumentados de tamaño. Esqueleto torácico sin evidencias de lesiones óseas traumáticas ni destructivas.
Impresión: Examen sin evidencias de metástasis de primario conocido. Ateromatosis aórtica.